Tomografía computada de tórax

Antecedentes clínicos de Ca de colon etapa III en quimioterapia adyuvante en control. TBC antigua. Se dispone de tomografía computada previa del 11 de julio del 2018 para comparar. Hallazgos. Tráquea y bronquios principales permeables. Compromiso fibro retráctil del lóbulo superior derecho asociado bandas pleuroparenquimatosas y atelectasia segmentaria. Determina bronquiectasias cilíndricas. Persiste el area condensante irregular en segmento superior del lóbulo inferior derecho asociado a algunas bronquiectasias por tracción, que ha aumentado de tamaño, mide 33 mm en la actualidad siendo previamente de 26 mm. Se han agregado nódulos satélites periféricos de hasta 5 mm y leve rellene bronquiolar adyacente. Nódulo de 3 mm en lóbulo superior izquierdo, sin cambios. Granulomas calcificados pulmonares bilaterales. No se ha agregado derrame pleural. Corazón de tamaño y configuración normales. Aorta torácica y arteria pulmonar sin cambios. Catéter yugular derecho con extremo distal en vena cava superior. No se observan adenopatías mediastínicas o hiliares. Pequeño lipoma deltoideo izquierdo. Cambios degenerativos de la columna dorsal. No se han agregado lesiones óseas destructivas.

Impresión:
Control Ca de de colon en quimioterapia adyuvante. Incremento de tamaño de la lesión del lóbulo inferior derecho que puede corresponder a reactivación de una TBC. Una enfermedad metastásica parece menos probable. Resto sin variación.